Tomografía computada de tórax
Hallazgos: Árbol tráqueo-bronquial principal permeable. Grandes vasos mediastínicos de trayecto y calibre normales. Pulmones bien insuflados, sin imágenes de condensación. Nódulo calcificado en segmento medial de lobulo medio. No se observa derrame pleural. No se observa linfonodos mediastínicos aumentados de tamaño. Corazón de tamaño normal. Esqueleto toráxico sin lesiones. Cálculo calcificado vesicular de 37 mm .
Impresión: TC de tórax sin hallazgos significativos. Colelitiasis.